Descripción de hallazgos:
El origen de las arterias coronarias es normal. Medición de calcio coronario es de 0 unidad Agatston (UA), lo que traduce ausencia calcificaciones cuantificable. Grandes vasos mediastínicos de calibre conservado. Corazón de tamaño normal. No se observa derrame pleural ni pericárdico. No se identifican linfonodos mediastínicos mayores de 10 mm. Parénquima pulmonar sin focos de condensación ni nódulos sospechosos. Esqueleto torácico no se observan lesiones óseas destructivas. Disminución de la densidad del parénquima hepático.

Impresión diagnóstica:
Score de Calcio de 0 UA, lo que traduce ausencia de calcificaciones cuantificables. Esteatosis hepática.